TC DE TÓRAX

HALLAZGOS:
Árbol traqueobronquial principal permeable. Algunas secreciones traqueales. Engrosamiento difuso parietal de la vía aérea. No se observa focos de condensación ni nódulos pulmonares sospechosos. Trazas de enfisema centrolobulillar. No se observa derrame pleural ni engrosamientos pleurales. En particular, se identifica prominencia del tejido adiposo extrapleural en la base pulmonar izquierda, que se corresponde con alteración visualizada en radiografía. Grandes vasos mediastínicos de calibre habitual. Placas de ateroma cálcicas aórticas. Corazón de tamaño normal, sin derrame pericárdico. Calcificación de velos valvulares aórticos y de arterias coronarias. No se observa linfonodos mediastínicos mayores a 10 mm. Sin lesiones óseas de aspecto agresivo. Pequeña hernia hiatal por deslizamiento.

IMPRESIÓN:
Ateromatosis aórtica y coronaria.